TC de tórax

Hallazgos:
Árbol tráqueo bronquial principal permeable. Nódulo de atenuación en vidrio esmerilado en la porción medial del segmento superior del lóbulo inferior derecho de 11 mm no presente en estudio previo. Otros dos nódulos de hasta 3 mm sub sólidos , en los segmento apical y anterior del lóbulo superior derecho, no presentes en estudio previo. Dos nódulos sólidos de 3 mm en los segmentos basal anteromedial y basal lateral del lóbulo inferior izquierdo, sin cambios con respecto a estudio previo. No se observan imágenes de condensación. Superficies pleurales y pericardio sin alteraciones. Corazón de tamaño normal. Grandes vasos mediastínicos de trayecto y calibre normales, permeables. No se observa linfonodos mediastínicos aumentados de tamaño. Esqueleto torácico sin lesiones infiltrativas ni destructivas evidentes.

Impresión:
Nódulos pulmonares bilaterales de naturaleza indeterminada, algunos de ellos sub sólidos. Se sugiere control en 3 meses.